TOMOGRAFÍA COMPUTADA DE TÓRAX

DESCRIPCIÓN DE HALLAZGOS:
Examen técnicamente adecuado, con buena opacificación de la arteria pulmonar y sus ramas. No se observan defectos de lleno del árbol arterial pulmonar compatibles con trombos. Tronco de la arteria pulmonar de 21 mm de diámetro. Cámaras cardíacas de tamaño conservado, con relación VD/VI < 1. Grandes vasos mediastínicos sin alteraciones. Linfonodo mediastínico prevascular de 10 mm. Superficies pleurales y pericardio sin alteraciones. Árbol traqueo-bronquial principal permeable, con tubo traqueal situado 22 mm de la carina. Atelectasias parciales de ambos lóbulos inferiores. No se observan nódulos pulmonares sospechosos. Fracturas de los arcos costales anteriores de la tercera y cuarta costillas derechas y quintas costillas bilaterales. Sonda enteral con extremo distal intraabdominal.

IMPRESIÓN:
Examen sin evidencia de tromboembolismo pulmonar. Opacidades atelectásicas bibasales. Adenopatía mediastínica aislada, inespecífica. Fracturas costales bilaterales.